TOMOGRAFÍA COMPUTADA DE TÓRAX
HALLAZGOS: Tráquea y bronquios principales permeables. No se observan imágenes de condensación ni nódulos pulmonares sospechosos. Retículo subpleural bilateral de predominio basal, sin cambios significativos. No se observa derrame pleural ni pericárdico. Electrodos epipericárdicos. Corazón de tamaño normal. Cambios postquirúrgicos de reemplazo valvular aórtico y de aorta ascendente. Restantes segmentos de aorta torácica de calibre conservado. Trombo hipodenso de la aorta ascendente ya conocido, no ha variado significativamente en morfología ni extensión. Arteria vertebral derecha de aspecto hipoplásico. Linfonodos mediastínicos menores a 10 mm. No se observan lesiones óseas infiltrativas ni destructivas en esqueleto torácico. En particular no se observan fracturas costales.
IMPRESIÓN: Compromiso pulmonar intersticial bilateral, estable. Trombo organizado periférico de la prótesis de aorta ascendente sin cambios significativos. Resto del estudio sin nuevos hallazgos.